Informe de TC de tórax

Hallazgos:
Vía aérea principal permeable. No se observan focos de condensación pulmonares ni nódulos sospechosos. Nódulos sólidos pericisurales en los segmentos superior y basal anterior del lóbulo inferior izquierdo y del segmento basal anterior del lóbulo inferior derecho, con aspecto de linfonodos intrapulmonares. No se observa derrame pleural ni neumotórax. Corazón aumentado de tamaño a expensas de cavidades izquierdas. Calcificaciones en las arterias coronarias. No se observa derrame pericárdico. Marcada ateromatosis de la aorta, predominantemente no calcificada, con placas de superficie ulcerada en el arco y aorta descendente. Dilatación fusiforme de la aorta descendente supradiafragmática, con un diámetro máximo de 55 x 52 mm aproximadamente, una extensión en el plano cefalocaudal de 90 mm y que se asocia a trombo parietal de hasta 15 mm de espesor, parcialmente ulcerado. No se observa extravasación de medio de contraste de la aorta ni cambios inflamatorios perivasculares. Arteria pulmonar de calibre normal. Vía venosa central con extremo distal en aurícula derecha. No se observa linfonodos mediastínicos aumentados de tamaño. Hernia hiatal con ascenso del fondo y parte del cuerpo del estómago al tórax. Esqueleto torácico sin lesiones traumáticas ni destructivas.

Impresión diagnóstica:
Estudio sin evidencia de diseminación torácica de su primario conocido. Ateromatosis aortocoronaria. Aneurisma de aorta descendente. Cardiomegalia. Hernia hiatal.